HALLAZGOS:
Árbol tráqueo-bronquial principal permeable. Grandes vasos mediastínicos de trayecto y calibre normal. Pulmones bien insuflados, foco de condensación en el lóbulo postero inferior del lóbulo inferior izquierdo No se observa derrame pleural. Corazón de tamaño normal. No se observa derrame pericárdico Adenopatias precarinales y pre traqueales de hasta 19 mm de diametro

IMPRESIÓN:
Foco de condensación en el segmento postero inferior del lóbulo inferior izquierdo. Adenopatias mediastínicas